Tomografía computada de tórax
Hallazgos: Traquea y bronquios principales permeables. Pulmones adecuadamente insuflados, sin imágenes de consolidación o nódulos. Superficies pleurales normales. No hay derrame pericárdico. Corazón y vasos del mediastino de calibre y trayecto conservado. No se mostró adenopatías mediastínicas hiliares, calcificación ateromatosa del arco aórtica, arterias coronarias y aorta descendente En ventana ósea no se demostró evidencia de una lesión.
Impresión: Sin evidencia de diseminación torácica. Ateromatosis aortocoronaria.